Informe de TC de tórax

Hallazgos:
Tráquea y bronquios principales permeables. Parénquimas pulmonares de volumen y arquitectura normal, no observo evidencia de compromiso intersticial, nódulos o masas pulmonares. Mediastino libre sin adenopatías. Corazón y grandes vasos de calibre y trayecto normales. No observo derrame pleural o pericárdico.

Impresión:
Sin hallazgos patológicos significativos.